Informe de TC de tórax
Hallazgos: Árbol tráqueo-bronquial principal permeable. Grandes vasos mediastínicos de trayecto y calibre normal. Placa calcificada en el tronco arterial braquiocefálico. Pulmones bien insuflados, sin sombras de condensación ni nódulos. No se observa derrame pleural. No se observa linfonodos mediastínicos aumentados de tamaño. Corazón de tamaño normal. Calcificaciones en arterias coronarias. Pequeña hernia diafragmática posterior izquierda con contenido adiposo.
Impresión: Ateromatosis calcica coronaria y del tronco arterial braquiocefálico derecho.